Informe de TC de tórax

Hallazgos:
Aorta torácica de calibre conservado en todos sus segmentos., con diámetro máximo de 30 mm en aorta ascendente. Presenta algunas placas ateromatosas mixtas en el arco y aorta descendente. Troncos vasculares supraaórticos permeables, con leves placas parietales calcificadas. Origen de la AC común izquierda desde el tronco arterioso como variante. Arterias bronquiales derechas de pequeño calibre, que nacen desde el arco aórtico y miden menos de 2 mm. Tronco de la arteria pulmonar de calibre conservado, mide 28 mm. En este estudio no dirigido ya no se identifican los trombos en ramas segmentarias para el segmento basal posterior y subsegmentarias para el segmento basal medial del lóbulo inferior derecho. Corazón de tamaño conservado. Ateromatosis coronaria y de vasos supraaórticos. Cambios postquirúrgicos de lobectomía superior derecha y stents traqueal y en bronquios principales. Persisten las bronquiectasias e imágenes de impactación mucosa en el lóbulo medio. Discreta diminución de densidad de los pequeños focos de de condensación periféricos y relleno alveolar descritas en lóbulo medio, siendo actualmente escasas. También han disminuido en número las numerosas opacidades nodulares sólidas y en vidrio esmerilado en lóbulos inferiores, particularmente en el izquierdo. Persiste sin cambios significativos masa hiliar derecha descrita en estudio previo. Engrosamiento irregular de los septos, que no ha variado significativamente. No se observa derrame pleural significativo. Mínima cantidad de líquido pericárdico, sin cambios. Adenopatías mediastínicas e hiliares, similares. No han aparecido lesiones óseas agresivas en esqueleto torácico. Nódulos tiroideos sin cambios.

Impresión diagnóstica:
Persiste el compromiso inflamatorio-infeccioso peribronquial y de la vía aérea distal, con disminución de las imágenes de condensación del lóbulo medio y de las múltiples opacidades nodulares en ambos lóbulos inferiores. Bronquiectasias en lóbulo medio. En este estudio no dirigido ya no se aprecian los trombos en ramas segmentarias y subsegmentarias del lóbulo inferior derecho. Masa hiliar, sin cambios. Ateromatosis aorto coronaria y de vasos supraaórticos. Resto del estudio sin cambios significativos que consignar.